Informe de TC de tórax
Antecedentes clínicos: Neoplasia de colon transverso.
Hallazgos: Vía aérea permeable. Parénquima sin focos de condensación o nódulos sospechosos. Pleura normal. Aorta de trayecto y calibre normal. Placas de ateroma en la pared aórtica y troncos supraaórticos. Corazón levemente aumentado de tamaño. Linfonodos hiliares y mediastínicos de tamaño normal. Esófago de grosor conservado. Estructura ósea sin lesiones destructivas o infiltrativas.
Impresión: Examen sin evidencia de diseminación en el tórax.